TC de tórax
Hallazgos: Arbol bronquial permeable. No se observan linfonodos mediastínicos aumentados de tamaño. Tampoco se identifican colecciones mediastinicas ni neumomediastino. Corazón de adecuado tamaño, sin alteraciones. Aorta de trayecto y calibre habitual. En el lóbulo medio se identifica una bula de 6 mm. No se observan masas ni focos de condensación. No se observa derrame pleural ni neumotórax. Aumento de la densidad del tejido subcutáneo de la región anterior del cuello, sin identificarse compromiso de los planos profundos.
Impresión: Cambios inflamatorios del tejido subcutáneo de la región anterior del cuello, sin identificarse compromiso mediastinicos.